TC de tórax
Descripción de hallazgos: Tráquea y bronquios principales permeables. No se observa linfonodos mediastínicos aumentados de tamaño. Corazón de tamaño normal. Pericardio fino. Grandes vasos mediastínicos de trayecto y calibre normales. No se observan nódulos pulmonares sospechosos. Nódulos tiroideos algunos calcificados. Cateter de quimioterapia con su extremo distal en vena cava superior.
Impresión: Control Ca de colon. Sin evidencias de diseminación intratorácica de su enfermedad de base. Bocio multinodular.